TC de tórax
Descripción de hallazgos: Árbol traqueo-bronquial principal permeable. Pulmones adecuadamente insuflados Se mantiene sin variación el nódulo peribronquial del lóbulo superior derecho (imagen 101). No se observan focos de condensación ni han aparecido otros nódulos sospechosos. No se observa derrame pleural ni neumotórax. Corazón de tamaño normal. Sin derrame pericárdico. Persiste la imagen quística en el mediastino anterior, sin cambios. Grandes vasos mediastínicos de calibre normal. Ateromatosis cálcica del arco aórtico y aorta descendente. No se observan linfonodos mediastínicos aumentados de tamaño. No se identifican lesiones óseas de aspecto agresivo. Nódulos tiroideos bilaterales.
Impresión diagnóstica: Nódulo peribronquial del lóbulo superior derecho, sin cambios. Pequeño quiste de mediastino anterior, sin variación. Ateromatosis aórtica. Nódulos tiroideos.